Tomografía computada de tórax
Descripción de hallazgos: Árbol traqueo-bronquial permeable. Discreta dilatación de bronquios segmentarios y subsegmentarios en lóbulos inferiores. Sin imágenes de condensación ni nódulos sospechosos. Bandas atelectásicas bibasales. Superficies pleurales y pericardio sin alteraciones. Corazón de tamaño normal Grandes vasos mediastínicos de calibre y trayecto normal. Placas ateromatosas aórticas y en ramas supra-aorticas. No se observa linfonodos mediastínicos aumentados de tamaño Esqueleto torácico sin evidencia de lesiones traumáticas ni infiltrativas evidentes. Pequeña hernia diafragmática posterior derecha con contenido adiposo.
Impresión: Ateromatosis aórtica.